TOMOGRAFÍA COMPUTADA DE TÓRAX
HALLAZGOS: Árbol traqueo bronquial principal permeable. Pulmones adecuadamente insuflados, sin imágenes de condensación. No se observan nódulos pulmonares sospechosos, el nódulo visible en examen previo no está presente en este control. Opacidad nodular subpleural del lóbulo medio, sin cambios respecto a examen previo. Superficies pleurales y pericardio sin alteraciones. Corazón de tamaño normal. Grandes vasos mediastínicos de calibre y trayecto conservado. Catéter con reservorio en pared torácica izquierda, con extremo distal insinuado en vena cava superior, sin cambios respecto a examen previo. No se observan linfonodos mediastínicos aumentados de tamaño. No se observan lesiones óseas destructivas en esqueleto torácico.
IMPRESIÓN: Examen sin hallazgos de diseminación de su patología de base.